Tomografía computada de tórax

Hallazgos:
Árbol traqueo-bronquial principal permeable. Prácticamente ha desaparecido el contenido hipodenso endobronquial derecho. Leve engrosamiento difuso de la pared del bronquio intermedio y bronquios segmentarios para lóbulo inferior derecho. Persiste el tejido con densidad partes blandas que rodea bronquio principal derecho y que se extiende al mediastino, de leve menor cuantía, aunque sigue teniendo leve disminución del calibre de la vía aérea a este nivel. Tenues opacidades en vidrio esmerilado apicales izquierdas, asociado a mínimo engrosamiento septal liso sin cambios significativos. No han aparecido nuevos focos de relleno alveolar. Se mantiene atenuación en mosaico pulmonar bilateral. Atelectasia crónica parcial del lóbulo superior izquierdo. No se observan focos de condensación ni derrame pleural. Se han resuelto las opacidades en vidrio esmerilado centrolobulillares del lóbulo inferior derecho y prácticamente han desaparecido por completo los pequeños nódulos mal definidos peribronquiolares del lóbulo inferior izquierdo, persistiendo dilatación bronquiolar asociada. Corazón de tamaño normal. No se observa derrame pericárdico. Grandes vasos mediastínicos de trayecto y calibre normales. No se observa linfonodos mediastínicos aumentados de tamaño. Esqueleto torácico sin lesiones traumáticas ni infiltrativas evidentes. Catéter yugular derecho con extremo en vena cava superior.